Tomografía computada de tórax
Descripción de hallazgos: Tráquea y bronquios principales permeables. Algunas secreciones traqueales. No se observan focos de condensación pulmonar ni nódulos pulmonares sospechosos. Superficie pleural y pericárdica sin alteraciones. Corazón de tamaño normal. Grandes vasos mediastínicos de trayecto y calibre normal. No se observan linfonodos mediastínicos aumentados de tamaño. Esqueleto torácico sin lesiones.
Impresión: Examen sin hallazgos significado patológico.